Tomografía computada de tórax
Descripción de hallazgos: Múltiples adenopatías mediastínicas supra aórticas, paratraqueales, subcarinales y la ventana aortopulmonar. Adenopatías hiliares bilaterales. Corazón y grandes vasos mediastínicos de calibre y trayecto normal. Vía aérea central permeable. Parénquima pulmonar de volumen conservado, presentando micronódulos de distribución perilinfática predominando en lóbulo superior derecho y lóbulo medio, y en menor medida en lóbulo superior izquierdo. En el lóbulo inferior izquierdo se observa nódulos de mayor tamaño que alcanzan hasta 9 mm (imagen 203). Superficies pleurales, pericardio sin alteraciones. En la estructura ósea no observo lesiones traumáticas ni destructivas. Imagen del abdomen superior muestra glándulas suprarrenales, hígado, bazo de aspecto normales en segmentos visibles.
Impresión: Adenopatías mediastínicas e hiliares asociadas a patrón micronodular pulmonar, hallazgos característicos de sarcoidosis.